Hallazgos: Pulmón derecho hiperinsuflado en forma compensatoria. No se observan nódulos. Bandas lineales de aspecto residual en la base derecha. Neumonectomía izquierda. Engrosamiento y calcificaciones pleurales izquierdas residuales. Aumento de diámetro de la arteria pulmonar, la que alcanza un diámetro de 3.4 cm. Ateromatosis aórtica y de arterias coronarias. Aumento de tamaño de ventrículo derecho. Leve derrame pericárdico. Quistes renales. Nódulos tiroideos.
Impresión: Neumonectomía izquierda. Aumento de tamaño de arteria pulmonar y del ventrículo derecho concordante con los antecedentes del paciente. Leve derrame pericárdico. Engrosamiento pleural y calcificaciones izquierdas residuales.